Hallazgos: Árbol traqueobronquial permeable. Calcificación parietal parcial de vía aérea central y periférica. Secreciones en la tráquea. Bandas pleuroparenquimatosas retráctiles en el segmento apical del lóbulo superior derecho y apicoposterior del lóbulo superior izquierdo, que determinan pequeñas bronquiolectasias por tracción. No se observa imágenes de condensación. Nódulo calcificados de 2 mm, uno en segmento basal lateral de LID (imagen 183) y dos en segmento lateral de LM (imagen 246 y 247), benignos. No se observa nódulos sospechosos. Grandes vasos mediastínicos de trayecto y calibre normal. Ateromatosis de aorta ascendente, cayado y descendente y de vasos supraaórticos. Corazón de tamaño normal. Placas cálcicas en vasos coronarios. Pequeño linfonodos paracardíacos bilaterales de hasta 5 mm. Tejido con densidad partes blandas peribroncovascular hiliar bilateral, algo mayor a derecha, de hasta 12 mm de espesor, sin delimitarse adenopatías por criterio de tamaño. Esqueleto torácico sin lesiones traumáticas ni infiltrativas evidentes. Nódulos tiroideos bilaterales, el mayor se encuentra en el lóbulo derecho y mide 10 mm.
Impresión: Tejido de partes blandas perihiliar bilateral, que, dado el antecedente, puede ser de origen residual. Cambios cicatriciales en los lóbulos superiores. Nódulos tiroideos. Ateromatosis aortocoronaria y de vasos supraaórticos.